Tomografía computada de tórax
Descripción de hallazgos: Arbol traqueo bronquial principal permeable. Se observa leve engrosamiento de las paredes bronquiales. Imágenes de relleno alveolar en lóbulos superiores, la mayoría de ellos nodulares y con algunos con broncograma, asociado a numerosos nódulos centrolobulillares, gran parte de ellos con morfología de árbol en brote. Pequeño nódulo de 5 mm en la cisura menor, de bordes poligonales, sugerente de linfonodo intracisural. Superficies pleurales y pericardio sin alteraciones. Corazón de tamaño normal. Grandes vasos mediastinicos de calibre y trayecto conservados. No se observa linfonodos mediastínicos aumentados de tamaño. Esqueleto torácico sin alteraciones.
Impresión: Compromiso infeccioso de lóbulos superiores que con mayor probabilidad corresponde a una TBC activa